Informe de TC de tórax
Hallazgos: Examen técnicamente adecuado, con buena opacificación de la arteria pulmonar y sus ramas. No se observan defectos de llene en el árbol arterial pulmonar compatibles con trombos. Tronco de la arteria pulmonar de 22 mm de diámetro. Cámaras cardiacas de tamaño conservado, con relación VD/VI < 1. Grandes vasos mediastínicos sin alteraciones. Cardiomegalia. Ateromatosis cálcica de la aorta torácica descendente, arco aórtico y tronco braquiocefálico derecho. Marcapasos en pared torácica anterior izquierda con electrodos con extremos en aurícula y ventrículo derechos. No se observan linfonodos mediastínicos aumentados de tamaño. Superficies pleurales y pericardio sin alteraciones. Árbol traqueo-bronquial principal permeable. Pulmones hipoinsuflados, sin imágenes de condensación ni nódulos. Se observa leve engrosamiento septal, asociado a escaso engrosamiento peribronquial, pricipalmente perihiliar, lígula y segmentos basales. Destaca además un patrón reticular en base pulmonar derecha, sin panalización. Bandas atelectásicas en segmeto apicoposterior izquierdo. Espondilosis multisegmentaria.
Impresión: Examen sin evidencias de tromboembolismo pulmonar. Hallazgos descritos en campos pulmonares pueden estar en contexto de congestión pulmonar por su patología de base. Ateromatosis de aorta torácica descendente, arco aórtico y tronco braquiocefálico derecho. Espondilosis multisegmentaria.